Tomografía computada de tórax

Hallazgos:
Árbol tráqueo-bronquial principal permeable. Parénquima pulmonar derecho presenta severa disminución del volumen a expensas de atelectasia masiva a este nivel, de aspecto secuelar, con desplazamiento del mediastino y tracción del bronquio principal a este nivel donde se observan la presencia de múltiples bronquiectasias saculares y fusiformes, que reemplazan en forma prácticamente completa al parénquima, asociado a leve engrosamiento peribronquial, sin imágenes de niveles en su interior. Pulmón izquierdo sobreexpandido, en forma compensatoria. En el segmento ápicoposterior y segmento basal lateral del LII se observan opacidades en vidrio esmerilado que contactan la superficie pleural a este nivel. No se observa derrame pleural. Multiples linfonodos mediastínicos calcificados. No se observan linfonodos mediastínicos aumentados de tamaño. Aumento del diámetro del tronco de la arteria pulmonar. Corazón de tamaño normal.Leve cantidad de derrame pericárdico. Esteatosis hepática.

Impresión:
Atelectasia masiva del pulmón derecho que determina desplazamiento mediastínico ipsilateral, asociado a multiples bronquiectasias saculares y fusiformes a este nivel, de aspecto secuelar, sin signos tomográficos de complicación actual.Posible hipertensión pulmonar. Imagenes en vidrio esmerilado en segmento ápicoposterior del LSI y segmento basal lateral del LII, que pueden corresponder a proceso inflamatorio-infeccioso.